Tomografía computada de tórax

Descripción de hallazgos:
Artefacto por movimiento respiratorio hacia las bases. Tráquea y bronquios principales permeables. No se observa focos de condensación pulmonar. En el lóbulo superior derecho se observa dos áreas mal definidas de vidrio esmerilado. En el segmento superior del lóbulo inferior izquierdo se observa un nódulo subsólido de 5 mm (imagen 94), inespecífico. No se observa nódulos pulmonares sospechosos. Superficie pleural y pericardio sin alteraciones. Corazón de tamaño normal. Grandes vasos mediastínicos de trayecto y calibre conservados. Calcificaciones parietales aórticas y en el origen de los troncos supraaórticos. No se observa linfonodos mediastínicos ni hiliares mayores de 10 mm. No se identifica lesiones óseas de aspecto infiltrativo. Incurvación escoliótica de columna dorsolumbar de convexidad izquierda.

Impresión:
Focos de vidrio esmerilado del lóbulo superior derecho, pudieran ser de origen inflamatorio. Ateromatosis aórtica.